INFORME DE TC DE TÓRAX
ANTECEDENTES: Sospecha cáncer gástrico.
HALLAZGOS: Tráquea y grandes bronquios permeables. Pulmones adecuadamente insuflados con enfisema leve. Opacidades centrolobulillares agrupadas en lóbulo superior izquierdo, sugerente de bronquiolitis exudativa. Nódulo de 4 mm en lóbulo medio (imagen 185). Atelectasia subsegmentarias en ambos lóbulos inferiores. No observo derrame pleural, ni pericárdico. Corazón y vasos mediastínicos de calibre y trayecto normales. Calcificación leve ateromatosa del arco aórtico. No observo adenopatías mediastínicas. No se evidencia lesión ósea destructiva.
IMPRESIÓN: Pequeño nódulo pulmonar indeterminado. Foco de bronquiolitis en lóbulo superior izquierdo. Enfisema pulmonar leve.